Hallazgos: Se compara con tomografía computada previa. Adecuada opacificación del tronco de la arteria pulmonar. Sus ramas principales y segmentarias se observan permeables, sin defectos endoluminales sugerentes de trombosis. El tronco de la arteria pulmonar es de calibre normal (mide 24 mm). La relación VD-VI es menor a uno. La condensación de contornos bien definidos del segmento posterior del lóbulo superior derecho, ha aumentado discretamente de tamaño y se ha sumado un foco adyacente paracisural. La imagen de excavación ha desaparecido, sin embargo, el centro de esta condensación es hipodenso sugerente de parenquima necrosado. En el lóbulo superior derecho se identifican al menos 3 pequeños nódulos cavitados peribronquiales. Se observan algunos septos engrosados adyacentes. El foco de condensación periferico del segmento basal posterior del lobulo inferior derecho no ha variado. Numerosos linfonodos axilares derechos aumentados de tamaño. No se observan adenopatías mediastínicas. Derrame pleural laminar a derecha. Corazón de tamaño normal. No se observa derrame pericárdico.
Impresión: Examen negativo para TEP. Condensación pulmonar del lóbulo superior e inferior derecho, la primera con aumento de su tamaño y signos de necrosis, asociado a pequeños nódulos cavitados. En el diagnóstico diferencial considerar origen infeccioso. No es posible descartar la posibilidad de una vasculitis.